TC de tórax

Hallazgos:
Árbol traqueo-bronquial principal permeable. Escasas secreciones traqueales. Pulmones sin imágenes de condensación ni nódulos sospechosos mayores de 5 mm. Enfisema pulmonar paraseptal sustancial y leve centroacinar, de predominio en lóbulos superiores. Quistes enfisematosos de hasta 18mm. Atelectasias basales derechas subsegmentarias. Superficies pleurales y pericardio sin alteraciones. Tronco de la arteria pulmonar mide 25mm.Adecuada opacificación de la arteria pulmonar y de ramas principales, no identificando defectos de llene en vasos evaluables. Aorta torácica de calibre normal, con algunas placas ateromatosas. No se aprecian imágenes sugerentes de disección ni hematomas intramurales. Corazón de tamaño normal, con adecuada relación de las cámaras ventriculares. Stents y calcificaciones en vasos coronarios. No se observan linfonodos mediastínicos aumentados de tamaño. Dispositivo de quimioterapia en región pectoral izquierda con extremo del catéter en vena cava superior. Lesión mixta expansiva de séptima costilla derecha a nivel de la unión con el cuerpo vertebral, que presenta reacción perióstica adyacente e interrumpe la cortical.

Impresión:
Estudio sin evidencia de diseminación pulmonar de primario conocido. Lesión ósea expansiva costovertebral derecha de naturaleza indeterminada. Dado antecedentes se sugiere caracterizar con RM. Moderado enfisema pulmonar. Enfermedad coronaria. Ateromatosis aórtica.